Hallazgos: Árbol traqueo-bronquial principal permeable. Numerosos nódulos pulmonares bilaterales de hasta 7 mm, el mayor de ellos ubicado en el segmento basal lateral del lóbulo inferior derecho (imagen 196). el resto los nódulos miden entre 3 y 6 mm, presenta contornos bien delimitados y homogéneo. Algunos nódulos se observan calcificados. No se observa focos de condensación. Tenues opacidades reticulares bilaterales periféricas con predominio en lóbulos inferiores y tenue opacidad en vidrio esmerilado sin evidentes imágenes de fibrosis. Bandas atelectásicas bibasales. No hay derrame pleural. Corazón tamaño normal. Pericardio sin alteraciones. Grandes vasos mediastínicos trayecto calibre conservados. No hay adenopatías mediastínicas ni axilares. En el esqueleto torácico no se aprecian lesiones óseas destructivas. Algunos cambios degenerativos dorsolumbares.
Impresión diagnóstica: Nódulos pulmonares bilaterales, indeterminados. Leve reticulado subpleural bilateral.